INFORME DE TC DE TÓRAX

HALLAZGOS:
En el presente control se ha instalado un tubo de drenaje mediastínico, yuxtadiafragmático y con extremo distal en la región media. La colección del mediastino inferior ha disminuido significativamente. Persiste edema del tejido adiposo y leve cantidad de liquido en mediastino anterior, en una extensión aproximada de 16 x 32 x 56 mm en sus diámetros principales, sin cambios significativos. Han desaparecido las burbujas de gas descritas previamente. Persiste moderado derrame pericárdico, que se distribuye principalmente hacia lateral y posterior izquierdo. Corazón de tamaño normal. Prótesis mitral sin cambios. Tronco de la arteria pulmonar de 38 mm, sin cambios. Linfonodos paratraqueal inferior derecho de 12 mm y retrocrural derecho de 10 mm, sin cambios. Derrame pleural bilateral, de leve menor cuantía. No se observa signos de tabicación ni neumotórax. Atelectasia parcial de los lóbulos inferiores y subsegmentaria de lóbulos superiores, sin cambios significativos. CVC yugular derecho en VCS, sin cambios. Leve cantidad de líquido peri hepático y peri esplénico. Alambres de esternotomía media continuos, sin signos de dehiscencia. Resto sin cambios significativos que consignar.

IMPRESIÓN DIAGNÓSTICA:
Disminución significativa de la colección inferior del mediastino en relación a un tubo de drenaje instalado a este nivel. Pequeña colección en mediastino anterior, sin cambios en los controles. Derrame pleural bilateral, de leve menor cuantia. Atelectasia parcial de lóbulos inferiores y subsegmentaria de lóbulos superiores, sin cambios. Signos de hipertensión pulmonar.